Tomografía computada de tórax

Hallazgos:
Vía aérea principal permeable. No se observan imágenes de condensación. Pequeños nódulos pulmonares sólidos de 2 mm en el segmento anterior del LSD (imagen 145), de 6 mm en el segmento lateral del LM (imagen 176) y de 3 mm en la língula (imagen 151, 186). Estos nódulos no presentan cambios. No se observa nuevo nódulos. Nódulo de 3 mm intracisural izquierdo (imagen 157), compatible con linfonodo intrapulmonar. No se observa linfonodos mediastínicos mayores de 10 mm. Superficies pleurales y pericardio sin alteraciones. Corazón de tamaño normal. Grandes vasos mediastínicos de trayecto y calibre normal, permeables. Esqueleto torácico sin lesiones destructivas ni traumaticas. Reservorio de quimioterapia en pectoral izquierdo, con extremo distal de catéter insinuado en aurícula derecha.

Impresión diagnóstica:
Pequeños nódulos pulmonares bilaterales estables.